HALLAZGOS:
Se obtuvo una representación adecuada del tronco y las ramas de la arteria pulmonar mediante la inyección de medio de contraste endovenoso. El tronco y la arteria pulmonar se ven aumentados de calibre, alcanzando los 3,6 cm, se demostró una permeabilidad adecuada hasta el nivel subsegmentario, no se observa ramas disminuidas de calibre ni ocluidas. La aorta se ve de calibre normal. Corazón de tamaño normal. No observo derrame pericárdico. No hay derrame pleural. En el mediastino no se observan linfonodos aumentados de tamaño, existiendo algunos calcificados en el hilio pulmonar derecho. En el parénquima pulmonar no se observan focos de condensación, pequeñas bandas atelectásicas bibasales.

IMPRESIÓN:
Examen sin evidencias de tromboembolismo pulmonar. El aumento de tamaño del tronco de la arteria pulmonar sugiere hipertensión pulmonar.